Antecedentes: EPOC sobreinfectado. Cirrosis hepática. Ascitis.
Hallazgos: Tráquea y bronquios permeables. Persiste engrosamiento bronquial bilateral mayor en los lóbulos inferiores. Disminución de volumen global y bandas atelectásicas en ambos lóbulos inferiores, mayor a izquierda. Aumento atenuación en vidrio esmerilado y pequeña condensación del segmento superior del lóbulo inferior izquierdo. Banda atelectásica en la língula. No se observan nódulos sospechosos. Superficies pleurales sin engrosamientos o derrame. Aorta torácica y arteria pulmonar de calibre conservado. Placas de ateroma en la pared aórtica y arterias coronarias. Corazón de tamaño normal. No se observan adenopatías hiliares o mediastínicas. Estructura ósea sin lesiones destructivas o infiltrativas. Osteopenia. Signos de daño hepático crónico y ascitis.
Impresión diagnóstica: Signos inflamatorios bronquiales, mayor en los lóbulos inferiores. Pequeño foco de condensación con vidrio esmerilado en el lóbulo inferior izquierdo. Banda atelectásicas basales bilaterales.